Informe de TC de tórax

Descripción de hallazgos:
Tráquea y bronquios principales permeables. Nódulo de 5 mm en el segmento basal lateral del LID (imagen 219). Nódulo subpleural de 4 mm en el segmento basal posterior del LID (imagen 305). Dos nódulos de 4 mm en el segmento basal posterior del LII (imagen 195 y 211). En la porción más caudal de este segmento se observa al menos otros tres nódulos de hasta 4 mm (imagen 248 y 260). Nódulo de 5 mm en el segmento basal lateral del LII (imagen 249). Granulomas calcificados basal derecho de 7 mm y ápico posterior izquierdo de 2 mm. Moderado enfisema centrolobulillar y paraseptal, de predominio en lóbulos superiores. Superficies pleurales lisas. No se observa derrame pleural. Corazón de tamaño normal. Grandes vasos del mediastino permeables, aparente dilatación de la raíz aórtica, en este estudio no gatillado. Linfonodos del mediastino de tamaño normal, algunos de ellos calcificados. Esqueleto torácico sin alteraciones significativas.

Impresión:
Pequeños nódulos pulmonares bilaterales, de naturaleza indeterminada. Enfisema pulmonar.